Informe de TC de tórax
Hallazgos: Masa hiliar derecha de límites parcialmente definidos, de densidad heterogénea, con áreas hipodensas, mide aproximadamente 7,4 x 5,5 cm en su mayores dimensiones en el plano axial, determinando obstrucción del bronquio intermedio y especialmente en bronquio lobar inferior, alcanza la línea media hasta el nivel de la carina, envuelve la vena pulmonar inferior y desplaza la vena pulmonar superior, además contacta estrechamente la pared posterior de arteria pulmonar derecha, sin identificarse un plano de clivaje adiposo entre masa y esta estructura. La masa también contacta la superficie del diafragma a derecha, el que se encuentra ascendido. No se observa derrame pleural. Nódulo pleural en el segmento anterior del lóbulo superior derecho de aproximadamente 26 mm y un nódulo adyacente a la pleura mediastínica en el segmento apical del lóbulo superior derecho, de centro hipodenso, de 17 mm. Los nódulos pulmonares descritos anteriormente no muestran cambios. Linfonodos levemente aumentados de tamaño en la región prevascular izquierda y en el grupo paracardíaco derecho hasta 9 mm. Adenopatía hiliar derecha de 20 mm en el eje menor y conglomerado adenopático paratraqueal inferior derecho de 21 x 25 mm. Linfonodo subaórtico de 7 mm. Grandes vasos mediastínicos permeables, con extensas placas de ateroma parietales aórticas de predominio hipodenso, ulceradas en la aorta descendente. Mínima dilatación de arterias bronquiales desde aorta descendente a pulmón derecho. Esqueleto torácico sin lesiones infiltrativas. Nódulo tiroideo derecho posterior de 11 mm. Resto del examen no muestra variaciones significativas.